TC de tórax
Hallazgos: Aorta torácica permeable, de calibre normal en todos sus segmentos. Se observan múltiples placas de ateroma calcificada en aorta torácica. Los vasos supraaórticos son permeables, de calibre conservado, con placas de ateroma calcificada. Las medidas de la aorta torácica son las siguientes: Segmento Medida (mm) Anillo valvular 26 Región sinusal 35 Unión sinotubular 30 Aorta ascendente 37 Cayado aortico 35 Aorta descendente 31 Calcificaciones coronarias derechas e izquierdas. Corazón de tamaño conservado. Tronco de la arteria pulmonar dilatado, mide hasta 4 cm de diámetro. La relación ventrículo derecho - ventrículo izquierdo es menor a 1. No hay defectos de llene en arterias pulmonares. Arbol traqueo bronquial principal permeable. No se observan focos de condensación. Bronquiectasias cilíndricas en el lóbulo medio y segmentos posteriores de los lóbulos inferiores Pequeño nódulo de 4 mm en segmento basal lateral del lóbulo inferior izquierdo. Pequeña hernia de Bochdalek derecha, con contenido adiposo. No se observan linfonodos mediastínicos aumentados de tamaño.
Impresión: Ateromatosis calcificada de aorta torácica, vasos supraaórticos y coronarias derecha e izquierda. Dilatación de arteria pulmonar y sus ramas derecha izquierda, que puede estar en el contexto de hipertensión pulmonar. Pequeño nódulo de aspecto indeterminado basal izquierdo. Bronquiectasias cilíndricas bilaterales. Pequeña hernia de Bochdalek derecha.